Tomografía computada de tórax

Hallazgos:
Catéter venoso central en vena cava superior. Al comparar con estudio previo ha aumentado levemente el derrame pleural y persiste condensación atelectásica en los lóbulos inferiores. Nódulos pulmonares de hasta 3 mm bilaterales sin variaciones. Corazón y grandes vasos sin cambios. Persiste leve derrame pericárdico.